Tomografía computada de tórax

Hallazgos:
Volúmenes pulmonares conservados. Componente de enfisema centro-acinar de predominio hacia los vértices pulmonares. Pequeñas imágenes de aspecto cicatriciales en ambos vértices pulmonares y en segmento apical y ántero-medial del lóbulo pulmonar inferior izquierdo. Tenues áreas de patrón en mosaico en las bases pulmonares. Pequeño granuloma calcificado en el lóbulo superior derecho. Tráquea y bronquios fuentes de trayecto y calibre conservado, permeables. Leve dilatación, asociado a engrosamiento parietal y leve irregularidad de bronquios segmentarios de ambos lóbulos pulmonares superiores. No se identifican adenopatías mediastínicas, hiliares ni axilares. Corazón levemente aumentado de tamaño, con extensas placas ateromatosas calcificadas en arterias coronarias. Aorta torácica de calibre conservado con finas placas ateromatosas calcificadas en el cayado. Tronco de la arteria pulmonar dilatada, alcanza 37 mm de diámetro transverso. Incidentalmente, se observa glándula tiroídea aumentada de tamaño, con presencia de nódulos hipodensos que miden 1,7 y 1,3 cm en lóbulos tiroideos derecho e izquierdo respectivamente. Ausencia quirúrgica de glándula suprarrenal derecha y riñón derecho, identificándose clips quirúrgicos en hilio renal derecho.

Impresión:
Signos de hipertensión pulmonar, concordante con antecedente de TEP crónico. Enfisema pulmonar. Nódulos tiroideos que se sugieren estudiar en forma dirigida. Ateromatosis aortocoronaria.